HALLAZGOS: Arbol tráqueo bronquial principal permeable. Engrosamiento parietal de bronquios segmentarios y subsegmentarios con distribución multilobar. Opacidades centro lobulillares mal definidas, y con disposición en árbol en brote del lóbulo medio, língula y ambos lóbulos inferiores. Atelectasias subsegmentarias de los segmentos basales posterior y lateral del lóbulo inferior izquierdo. Enfisema centro-lobulillar que predomina en ambos lóbulos inferiores. Además se identifican pequeñas áreas de enfisema para-septal. No se identifican imágenes de condensación. Granuloma calcificado en segmento ápico posterior del lóbulo superior izquierdo. Nódulos sólidos de 7 mm. en segmento basal posterior del lóbulo inferior derecho, y de 3 mm. de segmento posterior del lóbulo superior derecho.. No se identifica derrame pleural ni neumotórax. En el espacio mediastinico prevascular se identifica una masa de 50 x 50 x 36 mm, con densidad homogénea, de bordes definidos. Múltiples linfonodos mediastínicos e hiliares con calcificaciones. Grandes vasos mediastínicos de trayecto y calibre normales. Placas de ateroma de la pared aórtica, algunas calcificadas. Corazón de tamaño normal, sin derrame pericárdico.
IMPRESIÓN DIAGNÓSTICA: Signos de bronquiolitis que en contexto clínico adecuado puede tener origen infeccioso. Nódulos pulmonares sólidos del lóbulo inferior derecho de naturaleza indeterminada. Masa sólida del mediastino anterior. Se sugiere complementar con estudio contrastado para su mejor caracterización. Ateromatosis aórtica. Linfonodos hiliares y mediastínicos calcificados. Enfisema leve.